Tomografía computada de tórax
Antecedentes: Bocio multinodular intratorácico. Insuficiencia cardíaca.
Hallazgos: Disminución de calibre de la tráquea secundario a un aumento difuso de tamaño de la glándula tiroides, la cual se extiende a la región superior del mediastino, en mayor proporción en el lóbulo derecho. En la zona de menor diámetro la tráquea mide 13 x 10 mm en el plano anteroposterior y transversal respectivamente que determina un área de 2 cm². Hacia distal la tráquea presenta una área de 3,8 cm². Bronquios principales permeables. Engrosamiento bronquial en el lóbulo superior y particularmente el lóbulo inferior izquierdo. Focos de condensación y en vidrio esmerilado en la língula y el lóbulo inferior izquierdo, especialmente segmentos basales posterior y lateral. También se observa un foco de condensación basal derecho con vidrio esmerilado adyacente. Derrame pleural bilateral mayor a derecha, con densidad homogénea, sin signos de tabicación. Aorta torácica de trayecto y calibre conservado. Aumento calibre del tronco de la arteria pulmonar, mide 35 mm. Calcificaciones en arterias coronarias. Corazón aumentado difusamente de tamaño. Leve derrame pericárdico. No se observan adenopatías hiliares o mediastínicas. Troncos supraaórticos y retornos venosos sistémicos rechazados por el aumento de volumen tiroideo descrito previamente. Estructura ósea sin lesiones destructivas o infiltrativas. Leve cantidad de líquido libre periesplénico y perihepático.
Impresión diagnóstica: Bocio multinodular difuso con extensión intratorácica que determina una estenosis moderada de la tráquea. Focos de condensación y vidrio esmerilado en la língula y lóbulos inferiores compatible con un compromiso infeccioso. Derrame pleural bilateral mayor a derecha. Cardiomegalia. Aumento de calibre de la arteria pulmonar. Leve derrame pericárdico. Líquido libre intraabdominal.